Informe de TC de tórax
Hallazgos: Vía aérea principal permeable. No se observa focos de condensación ni nódulos sospechosos. Han aparecido algunas opacidades en vidrio esmerilado de distribución central en los lóbulos superiores. No se observa derrame ni engrosamientos pleurales sospechosos. Corazón de tamaño normal. Ateromatosis coronaria y stent coronarios. Grandes vasos mediastínicos de calibre normal. Placas de ateroma parietales aórticas parcialmente calcificadas, algunas hipodensas de superficie irregular en aorta descendente. No se observan adenopatías del mediastino. No se identifica lesiones óseas destructivas. Catéter de reservorio con extremo distal en vena cava superior.
Impresión: Vidrio esmerilado en lóbulos superiores no presente en examen previo, posiblemente de origen inflamatorio. Ateromatosis aortocoronaria.